TC de tórax

Hallazgos:
Árbol traqueo-bronquial principal permeable. No se observa focos de condensación ni nódulos sospechosos. Tampoco signos de enfermedad intersticial. No se observa derrame pleural. Calcificación puntiforme pleural anterior en el lóbulo superior izquierdo. Corazón de tamaño normal. Superficie pericárdica sin alteraciones. Grandes vasos mediastínicos de trayecto y calibre conservados. Linfonodos paratraqueal inferior e hiliar derechos calcificados. No se observa adenopatías. No se observan lesiones óseas destructivas. Espondilosis dorsal. Dos masas hepáticas calcificadas de 54 y 42 mm, compatibles con quistes hidatídicos. Divertículos en colon visible, sin signos de complicación.

Impresión:
Quistes hidatídicos hepáticos.